DESCRIPCIÓN DE HALLAZGOS: Vía aérea principal permeable. No se observa imágenes de condensación. No se observan nódulos pulmonares sospechosos. Superficies pleurales normales, sin derrame. Aorta permeable de calibre conservado, con algunas placas de ateroma parietales calcificadas. La arteria carótida común izquierda se origina del tronco común con el tronco traqueo cefálico izquierdo. La arteria pulmonar de calibre normal. Corazón de tamaño conservado. Linfonodos mediastínicos de tamaño normal. Pequeña hernia hiatal por deslizamiento. Leve dilatación de la vía biliar extrahepática e intrahepática central. Imagen quística bilobulada en el cuerpo del páncreas de aproximadamente 24 mm. de diámetro mayor.
IMPRESIÓN DIAGNÓSTICA: Ateromatosis cálcica aórtica. Pequeña hernia hiatal por deslizamiento. Lesión quística pancreática de naturaleza indeterminada, que se sugiere estudiar dirigidamente. Leve dilatación de vía biliar intra y extrahepática.